Descripción de hallazgos: Se obtiene contraste adecuado de la arteria pulmonar y sus ramas hasta el nivel segmentario. No se observan defectos de llene sugerentes de trombo. Derrame pleural bilateral de moderada cuantía mayor a derecha. Extenso foco de condensación y disminución de volumen del lóbulo inferior derecho. Foco de condensación de menor extensión en el lóbulo inferior izquierdo comprometiendo fundamentalmente los segmentos basales. En ambos lóbulos superiores se observa además focos parcheados de condensación. La masa de adenopatías no presentan cambios significativos.
Impresión: Examen sin evidencias de tromboembolía pulmonar. Derrame pleural bilateral. Condensaciones pulmonares multifocales.